Descripción de hallazgos:
Tráquea y bronquios principales permeables. Compromiso pulmonar difuso caracterizado por quistes subpleurales, áreas de aumento de leve densidad en vidrio esmerilado, de distribución preferente periférica con compromiso tanto de lóbulos superiores como inferiores. No observo áreas de consolidación. Pequeño nódulo pulmonar subpleural de 5 mm en el segmento lingular inferior. Aorta torácica alongada, tortuosa, con leve ateromatosis parietal. Corazón levemente aumentado de tamaño. No hay derrame pleural ni pericárdico. No hay adenopatías mediastínicas. Ganglio subcarinal calcificado. Fenómenos degenerativos disco-vertebrales dorsales de predominio en el segmento dorsal bajo, no observo lesiones óseas de aspecto sospechoso en este estudio.

Impresión diagnóstica:
Enfermedad pulmonar difusa con elementos de fibrosis y patrón de posible UIP. Pequeño nódulo de aspecto indeterminado. Fenómenos degenerativos discovertebrales dorsales.